Hallazgos: Árbol traqueo-bronquial principal permeable. No se observa focos de condensación ni nódulos sospechosos. Superficies pleurales y pericardio sin alteraciones. Corazón de tamaño normal. Grandes vasos mediastínicos de trayecto y calibre normal. No se observa linfonodos mediastínicos mayores a 10 mm de diámetro. No se identifican lesiones óseas traumáticas ni infiltrativas en esqueleto torácico. Cambios postquirúrgicos esófago gástricos. Nódulo tiroideo izquierdo.
Impresión diagnóstica: Estudio sin evidencia de diseminación torácica de primario conocido. Nódulo tiroideo izquierdo.